INFORME DE TC DE TÓRAX
HALLAZGOS: Árbol traqueo-bronquial principal permeable, irregularidad de la superficie traqueal y pequeños salientes de perfil a nivel de la carina y bronquio fuente izquierdo. Pulmones adecuadamente insuflados, sin imágenes de condensación ni nódulos. Superficies pleurales y pericardio sin alteraciones. Corazón de tamaño normal. Grandes vasos mediastínicos de calibre normales, elongación del segmento descendente de la aorta torácica y troncos supraaórticos. No se observan linfonodos mediastínicos aumentados de tamaño. Esqueleto torácico sin lesiones traumáticas ni infiltrativas evidentes. Clips quirúrgicos en el lecho vesicular.
IMPRESIÓN DIAGNÓSTICA: Examen sin hallazgos de significado patológico actual.